INFORME DE TC DE TÓRAX
DESCRIPCIÓN DE HALLAZGOS: Árbol tráqueo-bronquial principal permeable. Pulmones bien insuflados, con imágenes de condensación parcheada perifericas de predominio en lóbulos superiores, medio y língula, asociado a numerosos nódulos adyacentes centrolobulillares en árbol en brote y algunas opacidades en banda de aspecto atelectásico. Pequeño nódulo subpleural calcificado en segmento basal posterior del lobulo inferior izquierdo de aspecto benigno. No se observa derrame pleural ni neumotórax. Linfonodos mediastínicos aumentados en número, el mayor pre aórtico de 8 mm., Grandes vasos mediastínicos de trayecto y calibre normal. Corazón de tamaño normal. Leve disminución de altura del cuerpo vertebral de T11 en la plataforma superior.
IMPRESIÓN: Focos de condensación parcheados periférico y nódulos centrolobulillares de predominio en lobulos superiores y medio de aspecto inflamatorio-infeccioso. El diagnóstico etiológico incluye la posibilidad de infección por micobacterias. Linfonodos mediastínicos aumentados en numero.